Informe de TC de tórax

Hallazgos:
Árbol traqueo-bronquial principal permeable. Pulmones adecuadamente insuflados, sin imágenes de condensación ni nódulos. Pequeñas bullas subpleurales en el vértice derecho. Superficies pleurales y pericardio sin alteraciones. Hernia diafragmática posterior izquierda de contenido adiposo, sin signos de complicación. Corazón de tamaño normal. Grandes vasos mediastínicos de trayecto y calibre normales. No se observan linfonodos mediastínicos aumentados de tamaño. Esqueleto torácico sin lesiones traumáticas ni infiltrativas evidentes.

Impresión:
Sin evidencia de diseminación torácica.